TC DE TÓRAX

HALLAZGOS:
Árbol traqueo-bronquial principal permeable. Se ha resuelto casi completamente el compromiso parenquimatoso en vidrio esmerilado relleno alveolar que se observaba previamente. Solo persiste un tenue de aumento de atenuación pulmonar y opacidades lineales de bilaterales. Banda atelectásica en el segmento medial del lóbulo medio. Resolución del derrame pleural bilateral. Pericardio sin alteraciones. Corazón de tamaño normal. Calcificaciones en anillo valvular mitral y aórtico. Leve cantidad de líquido pericárdico. Grandes vasos mediastínicos de trayecto normal. El tronco de la arteria pulmonar sin cambios significativos de calibre, mide 30 mm. Calcificaciones parietales en el arco aórtico y aorta descendente. Linfonodos mediastínicos de tamaño conservado. Sin lesiones óseas traumáticas ni destructivas. Colelitiasis como hallazgo incidental.

IMPRESIÓN:
Resolución casi completa del compromiso parenquimatoso pulmonar. Regresión del derrame pleural.